Informe de TC de tórax
Descripción de hallazgos: Tráquea y bronquios principales permeables. Pulmones adecuadamente insuflados, sin imágenes de condensación. Nódulo de 6 mm (imagen 141) adyacente a cisura menor, en segmento anterior del lóbulo superior derecho, sin cambios significativos. Pequeño nódulo periférico de 3 mm en el segmento basal anteromedial del lóbulo inferior izquierdo (imagen 213), también sin cambios. Superficies pleurales y pericardio sin alteraciones. Corazón de tamaño conservado. Grandes vasos mediastínicos de trayecto y calibre conservado. No se identifica linfonodos mediastínicos, hiliares ni axilares aumentados de tamaño. Esqueleto torácico sin lesiones traumáticas ni destructivas.
Impresión: Pequeños nódulos pulmonares sin cambios.